Tomografía computada de tórax
Hallazgos: Examen técnicamente adecuado, lográndose una buena opacificación de la arteria pulmonar y sus ramas. No se observa defectos de llene en el árbol arterial pulmonar compatibles con trombos. El tronco de la arteria pulmonar mide 23 mm de diámetro. Cámaras cardíacas de tamaño conservado, con relación ventrículo derecho /ventrículo izquierdo menor a 1. Leve derrame pericárdico. Aorta torácica de calibre normal. Linfonodos mediastínicos de tamaño normal. Adenopatías hiliares derechas de hasta 13 mm. Adenopatía cervical inferior izquierda de 12 mm de diámetro. No se observa derrame pleural. Árbol tráqueo bronquial principal permeable. Discreto engrosamiento de paredes bronquiales y algunos fenómenos de impactación mucosa de la vía aérea periférica. Focos de relleno alveolar de distribución parcheada en los segmentos anterior y posterior del lóbulo superior derecho, segmento lateral del lóbulo medio y lóbulos inferiores con compromiso mayor en el lóbulo inferior derecho. También hay algunas opacidades en vidrio esmerilado y centrolobulillares en el lóbulo superior derecho. Menor densidad del parénquima en língula, lóbulo medio y lóbulos inferiores, ¿enfermedad la vía aérea pequeña?. Esclerosis parcheada del cuerpo vertebral y elementos posteriores de C6, inespecíficos, que impresionan de aspecto degenerativo. No se observa otras lesiones óseas traumáticas ni destructivas en el esqueleto torácico.
Impresión: Sin evidencias de tromboembolismo pulmonar. Focos de relleno alveolar bilaterales, que impresionan de origen inflamatorio-infeccioso. Adenopatías hiliares derechas y pequeña adenopatía cervical inferior izquierda, Leve derrame pericárdico.